Hallazgos:
Árbol tráqueo-bronquial principal permeable. En el bronquio izquierdo se identifica una imagen pseudo-nodular, de 3 mm, adyacente a la pared anterior, que posiblemente corresponda a secreciones. Secreciones en el bronquio para los segmentos lingulares. No se observa imágenes de condensación ni nódulos mayores de 4 mm. Superficies pleurales y pericardio sin alteraciones. Corazón de tamaño normal. Grandes vasos mediastínicos de calibre y trayecto conservado. No se observa linfonodos mediastínicos, axilares ni supraclaviculares mayores de 10 mm. Esqueleto torácico sin lesiones evidentes.

Impresión:
Examen sin evidencias de diseminación intratorácica.